TC de tórax
Hallazgos: Árbol traqueo-bronquial principal permeable. No observo imágenes de condensación ni nódulos. Ascenso de la cúpula frénica izquierda. Superficies pleurales y pericardio sin alteraciones. Corazón de tamaño normal. Grandes vasos mediastínicos de trayecto y calibre conservado. No observo linfonodos mediastínicos mayores 10 mm. Esqueleto torácico sin lesiones óseas de aspecto agresivo.
Impresión: Examen sin hallazgos de significado patológico.